Informe de TC de tórax
Hallazgos: Árbol tráqueo-bronquial principal permeable. Grandes vasos mediastínicos de trayecto y calibre normales. Pulmones bien insuflados, sin imágenes de condensación. No se observa derrame pleural ni neumotórax. No se observa linfonodos mediastínicos aumentados de tamaño. Sonda enteral con extremo en estomago. Corazón de tamaño normal. En ventana ósea no se observa lesiones traumáticas.
Impresión: Examen sin hallazgos patológicos.